TC DE TÓRAX

DESCRIPCIÓN DE HALLAZGOS:
Árbol traqueo - bronquial principal permeable, con escasas secreciones traqueales. Persisten sin cambios las opacidades lineales y reticulares subpleurales bilaterales de predominio basal, asociadas a bronquiolectasias por tracción y tenue vidrio esmerilado, que no han variado significativamente en cuantía ni extensión. No se ha agregado panalización. También se mantiene sin variación en el patrón micronodular perilinfático de predominio superior. No se observa focos de condensación ni nódulos sospechosos. Imagen quística aérea de 12 mm en segmento basal lateral del LID, inespecífica. No se observa derrame pleural. Superficie pleural sin engrosamientos. Grandes vasos mediastínicos de calibre conservado. Calcificaciones parietales aórticas. Adenopatía paratraqueal inferior derecha de 11 mm, estable respecto a estudio previo. Resto de los linfonodos mediastínicos de tamaño conservado, algunos con tenue calcificación. Corazón de tamaño normal, sin derrame pericárdico. Calcificaciones en arterias coronarias. Esqueleto torácico sin lesiones infiltrativas.

IMPRESIÓN DIAGNÓSTICA:
Hallazgos compatibles con neumoconiosis, con elementos de fibrosis pulmonar, estables. Ateromatosis aortocoronaria.